INFORME DE TC DE TÓRAX
HALLAZGOS: Aorta torácica de calibre y trayecto conservados en todos sus segmentos. Sin imágenes sugerentes de disección, hematoma ni aneurismas. Tronco de la arteria pulmonar de 23 mm de diámetro. Corazón de tamaño normal. Linfonodos mediastínicos de tamaño normal. Superficies pleurales y pericardio sin alteraciones. Árbol traqueo-bronquial principal permeable. Pulmones adecuadamente insuflados, sin imágenes de condensación ni nódulos sospechosos mayores de 6 mm. Esqueleto torácico sin lesiones infiltrativas.
IMPRESIÓN: Examen sin hallazgos patológicos que consignar.